Informe de TC de tórax

Hallazgos:
Vía aérea central permeable. Secreciones traqueales y en bronquio fuente izquierdo, con discreto engrosamiento bronquial. Parénquima pulmonar sin focos de condensación, ni nódulos sospechosos. Superficies pleurales sin alteraciones. Corazón de tamaño normal. Pericardio fino, sin derrame. Grandes vasos mediastínicos de trayecto y calibre normal. Tronco de la arteria pulmonar mide 22 mm. Linfonodos mediastínicos de tamaño normal. Esqueleto torácico sin lesiones agresivas. Pequeño foco de enostosis escapular derecho. Fractura clavicular izquierda tratada con placa y tornillos de osteosíntesis.

Impresión:
Algunos cambios inflamatorios de la vía aérea central. Resto del estudio, sin hallazgos patológicos.